TC de tórax

Antecedentes clínicos:
Quiste hidatídico en estudio. Insuficiencia cardíaca. Miocardiopatía dilatada.

Hallazgos:
Tráquea y bronquios permeables, de calibre conservado. Parénquima pulmonar sin focos de condensación. Opacidad nodular con algunas espículas en el lóbulo superior izquierdo, de 5 mm (imagen 41). Granuloma calcificado y cambios cicatriciales en el segmento superior del lóbulo inferior derecho. Leve engrosamiento septal en los lóbulos inferiores. Superficies pleurales normales, sin derrame. Aorta torácica de trayecto y calibre conservado. Placas de calcio en la pared aórtica, troncos supraaórticos y arterias coronarias. Aumento calibre del tronco de la arteria pulmonar, mide 34 mm. Corazón aumentado globalmente de tamaño. No se observan linfonodos hiliares o mediastínicos aumentados de tamaño. Cambios degenerativos de columna dorsal.

Impresión diagnóstica:
Opacidad nodular el lóbulo inferior superior izquierdo que sugiere controlar. Cardiomegalia. Aumento de calibre del tronco de la arteria pulmonar. Escasos signos de edema pulmonar. Aterosclerosis aórtica y coronaria